Informe de TC de tórax
Descripción de hallazgos: Árbol traqueobronquial principal permeable. Múltiples nódulos rodeados de vidrio esmerilado bilateral de distribución difusa. Engrosamiento discreto del intersticio interlobulillar. Superficies pleurales y pericardio sin alteraciones. Corazón de tamaño normal. Grandes vasos mediastínicos de trayecto y calibre normales. Adenopatía paratraqueal baja derecha de 15 mm. Otros linfonodos mediastínicos prominentes. No se aprecia lesiones óseas traumáticas ni destructivas.
Impresión: Nódulos pulmonares con halo en vidrio esmerilado bilaterales asociado a leve engrosamiento intersticial interlobulillar y adenopatías mediastínicas que pueden estar en contexto inflamatorio. Considerar causa infecciosa dentro del diagnóstico diferencial. No se puede descartar otras causas de ocupación alveolar. Controlar.